Informe de TC de tórax
Hallazgos: Tráquea y bronquios principales permeables. Pulmones poco insuflados, con opacidad hipoventilatoria bibasal. Enfisema de carácter leve con formación de bulas subpleurales en el vértice derecho. No se demostró adenopatías mediastínicas, aorta y arteria pulmonar de calibre normal. Corazón de tamaño conservado. No hay derrame pleural ni pericárdico. Arteria pulmonar de calibre normal, permeable. La aorta torácica moderadamente tortuosa, arterias bronquiales prominentes. Troncos supraaórticos permeables.
Impresión: Leve enfisema.